Descripción de hallazgos: Válvula aórtica bicúspide de velos finos, no calcificados. Dilatación aneurismática asimétrica de la porción tubular de la aorta torácica que inicia inmediatamente distal al anillo valvular, extendiéndose hasta aproximadamente el nivel del cruce con la arteria pulmonar derecha. Presenta un diámetro máximo de 49 mm y pared fina y regular. A distal, la aorta ascendente tubular retoma su calibre normal. Cambios por cirugía de reparación de coartación aórtica, con irregularidad parietal, presencia de clips perivasculares y leve disminución de calibre del lumen a nivel del itsmo, sin estenosis focal ni colaterales. No se identifican otras dilataciones en el resto de la aorta torácica y porciones visibles de la aorta abdominal Medidas de la aorta: Aorta torácica de calibre y trayecto conservados en todos sus segmentos. Segmento Medida (mm) Anillo valvular aórtico 19 x 22 Porción sinusal 32 x 29 Unión sino-tubular 29 x 34 Aorta ascendente proximal 49 x 47 Aorta ascendente distal 28 x 28 Arco aórtico transverso 17 x 18 Arco aórtico distal 17 x 17 Istmo 16 x 18 Aorta descendente 16 x 16 Aorta infradiafragmática 16 x 16 Aorta a la altura del tronco celíaco 15 x 15 Aorta a la altura de la arteria mesentérica superior 14 x 13 Aorta a la altura de las arterias renales 12 x 12 Aorta infrarrenal 10 x 10 Tronco de la arteria pulmonar de 18 mm de diámetro. Corazón de tamaño normal. Linfonodos mediastínicos de tamaño normal. Clips quirúrgicos en mediastino medio. Superficies pleurales y pericardio sin alteraciones. Árbol traqueo-bronquial principal permeable. Pulmones adecuadamente insuflados, sin imágenes de condensación, persiste un nódulo de 4 mm en lóbulo inferior izquierdo, sub sólido sin cambios. Esqueleto torácico sin lesiones.
Impresión diagnóstica: Dilatación aneurismática de la aorta ascendente tubular, el diámetro máximo ha aumentado en aproximadamente 2 mm con respecto a estudio previo. Nódulo pulmonar lóbulo inferior izquierdo, estables.